Antecedentes:
Derrame pleural en estudio, accidente cerebrovascular.

Descripción de hallazgos:
Artefacto por movimiento respiratorio, que degrada la calidad de imagen. Vía aérea principal permeable, con algunas secreciones en el lumen de la tráquea. Derrame pleural derecho moderado con densidad de agua, sin engrosamientos pleurales ni signos de loculación. Leve derrame pleural izquierdo. Atelectasia parcial del lóbulo inferior derecho. Atelectasias en banda en lóbulo medio, língula y lóbulo inferior izquierdo. Imagen quística pulmonar de 9 mm en segmento lateral del lóbulo medio, inespecífica. Grandes vasos mediastínicos permeables y de calibre conservado. Calcificaciones parietales aórticas. Corazón aumentado de tamaño, con crecimiento de la aurícula izquierda. Calcificaciones coronarias. No se observa derrame pericárdico. Linfonodos mediastínicos paratraqueales superiores e inferiores bilaterales, subaórticos y subcarinales de hasta 12 mm en el eje menor. Esqueleto torácico sin lesiones infiltrativas. Pequeños nódulos calcificados tiroideos bilaterales. Dilatación de la vía biliar extrahepática, mide 12 mm, afinándose hacia distal.

Impresión:
Moderado derrame pleural derecho y leve derrame pleural izquierdo. Pequeñas adenopatías mediastínicas, inespecíficas. Cardiomegalia. Ateromatosis aorto-coronaria.